Hallazgos: Artefacto de movimiento cardiaco y respiratorio, lo que limita parcialmente la evaluación del examen. Se logra buena opacificación de la arteria pulmonar y sus ramas. No se observan defectos de llene en el árbol arterial pulmonar compatibles con trombos. Tronco de la arteria pulmonar de 29 mm de diámetro. Corazón de tamaño aumentado a expensas de los atrios, con relación VD/VI < 1. Calcificaciones coronarias, en el plano valvular aórtico y del anillo de la válvula mitral. Reflujo del medio de contraste hacia la vena cava inferior grado VI. Aorta de calibre normal. Placas parietales calcificadas. No se observa adenopatías mediastínicas. Derrame pleural bilateral de leve cuantía. Árbol traqueo-bronquial principal permeable. Pulmones hipoinsuflados, con vidrio esmerilado difuso en mosaico y algunas opacidades de relleno alveolar en lóbulos inferiores. Esqueleto torácico sin lesiones traumáticas ni infiltrativas evidentes. Bocio multinodular. Quiste renal izquierdo.
Impresión: Examen sin evidencias de tromboembolismo pulmonar. Cardiomegalia, con crecimiento de ambas aurículas. Vidrio esmerilado bilateral que en parte es secundario a hipoinsuflación y posiblemente también en contexto de edema intersticial. Leve derrame pleural bilateral. Calcificaciones aorto-coronarias, del anillo mitral y del plano valvular aórtico.